Tomografía computada de tórax

Descripción de hallazgos:
Árbol traqueo bronquial principal permeable. No se observa focos de condensación. Densidades lineales pleuropulmonares apicales. No han aparecido nódulos de aspecto sospechoso. Superficies pleurales sin alteraciones. No se observa derrame pleural. Pericardio fino. Corazón de tamaño normal. En el mediastino medio derecho, en contacto con el pericardio adyacente al VD, se observa una lesión nodular ovalada homogénea, bien delimitada, con densidad de líquido, de aspecto quístico, de aproximadamente 33 x 29 mm en el plano axial, sin alteraciones del tejido adiposo circundante, prácticamente imperceptible en examen previo. Grandes vasos mediastínicos de trayecto y calibre conservados. No se observa linfonodos mediastínicos aumentados de tamaño. Esqueleto torácico sin lesiones traumáticas ni infiltrativas.

Impresión:
Lesión quística mediastínica paracardíaca derecha, de naturaleza indeterminada, no visible en examen previo.